Tomografía computada de tórax
Hallazgos: Examen técnicamente adecuado, con buena opacificación de la arteria pulmonar y sus ramas. Defectos de llene parcial, compatibles con trombos, ubicados en la arteria interlobar derecha, ramas segmentarias lateral y medial del lóbulo medio y ramas segmentarias superior, basal lateral y basal posterior del LID. Tronco de la arteria pulmonar de 28 mm de diámetro. Cámaras cardiacas de tamaño conservado, con relación VD/VI < 1. No se observa derrame pericárdico. Grandes vasos mediastínicos sin alteraciones. No se observan linfonodos mediastínicos aumentados de tamaño. Leve derrame pleural derecho. Árbol traqueo-bronquial principal permeable. Condensación pulmonar periférica en el lóbulo medio, que puede corresponder a un infarto o hemorragia pulmonar. Atelectasias subsegmentarias en ambos lóbulos inferiores. Esqueleto torácico sin lesiones.
Impresión: Tromboembolismo pulmonar multisegmentario derecho, sin signos de sobrecarga ventricular derecha. Condensación pulmonar periférica en el lóbulo medio, posiblemente corresponde a un area de infarto pulmonar. Leve derrame pleural derecho.